Descripción de hallazgos: Árbol traqueo-bronquial principal permeable. No se observa imágenes de condensación. Cicatriz pulmonar con material de sutura en vértice izquierdo. Enfisema pulmonar paraseptal asociado a bulas subpleurales en lóbulos superiores. Nódulo solido triangular en LID (imagen 212) con aspecto de linfonodo intraparenquimatoso y opacidad en vidrio esmerilado en LID de 8 mm (imagen 190), similares a estudio previo. Superficies pleurales y pericardio sin alteraciones. Corazón de tamaño normal. Grandes vasos mediastínicos de trayecto y calibre normales. Ateromatosis calcificada del arco aórtico. No se observan linfonodos mediastínicos aumentados de tamaño. Esqueleto torácico sin lesiones traumáticas ni infiltrativas evidentes. Reservorio de quimioterapia en región pectoral derecha, con extremo distal en vena cava superior.
Impresión: Nódulo pulmonar y opacidad en vidrio esmerilado derechas, sin cambios respecto a examen previo. Enfisema pulmonar bilateral. Ateromatosis calcificada aortica.